Tomografía computada de tórax

Hallazgos:
Árbol tráqueo-bronquial principal permeable. Grandes vasos mediastínicos de trayecto normal. La arteria pulmonar mide 19 mm de diámetro. Calcificaciones aórticas parietales. Pulmones bien insuflados, sin sombras de condensación . Nodulo solido de 9 mm de diámetro, con calcificaciones centrales en el segmento superior del lobulo inferior izquierdo.. No se observa derrame pleural. No se observa linfonodos mediastínicos aumentados de tamaño. Ganglios calcificados subcarinales. Corazón de tamaño normal.

Impresión:
Nódulo pulmonar izquierdo de aspecto benigno.